Tomografía computada de tórax

Hallazgos:
Examen con adecuada opacificación del tronco de la arteria pulmonar y sus ramas, sin identificarse defectos de llene compatibles con trombos. El tronco de la arteria pulmonar mide 19 mm. Aorta y vasos arteriales supraaórticos permeables y de calibre normal. Corazón de tamaño normal, sin signos de sobrecarga del ventrículo derecho. No se observa derrame pleural ni pericárdico. No se identifican linfonodos mayores de 10 mm. Vía aérea principal permeable. No se observan focos de condensación. No se identifican lesiones óseas de aspecto agresivo. Implantes mamarios bilaterales.

Impresión:
Examen sin evidencia de tromboembolismo pulmonar.